TC de tórax

Hallazgos:
Tráquea y bronquios principales permeables, de calibre normal. Pulmones adecuadamente insuflados sin imágenes de condensación ni nódulos sospechosos. No se identifican bulas. Pequeño quiste aéreo subpleural apical derecho de 3 mm, sin significado patológico Superficies pleurales y pericardio sin alteraciones. Corazón de tamaño normal. Grandes vasos mediastínicos de trayecto y calibre normal. No se observa linfonodos mediastínicos aumentados de tamaño. Esqueleto torácico sin lesiones infiltrativas ni traumáticas evidentes.

Impresión:
Estudio sin hallazgos patológicos.